TC de tórax
Descripción de hallazgos: Árbol traqueo-bronquial principal permeable. No se observan imágenes de condensación. Vidrio esmerilado subpleural de predominio porciones declives de lóbulos inferiores. Nódulos pulmonares sólidos bilaterales, el mayor tamaño mide 7 mm en el lóbulo medio (imágenes 154, 156, 191) No se observa derrame pleural ni pericárdico. Corazón de tamaño normal. Grandes vasos mediastínicos de trayecto y calibre normales. No se observan linfonodos mediastínicos aumentados de tamaño. Esqueleto torácico sin lesiones.
Impresión: Vidrio esmerilado subpleural posiblemente en contexto de hipoinsuflación, parece menos probable debido a contusión pulmonar. Nódulos pulmonares bilaterales, inespecíficos.